Informe de TC de tórax

Hallazgos:
Vía aérea principal permeable. Múltiples nódulos y masas pulmonares bilaterales de densidad homogénea distribuidas en todos los lóbulos. Atelectasias bibasales. Derrame pleural bilateral moderado, mayor a izquierda. Extensa masa superior derecha de 66 x 111 x 106 mm en sus diámetros transversal, longitudinal y anteroposterior, respectivamente. Presenta densidad homogénea y bordes bien definidos, sin invadir vía aérea ni estructuras vasculares adyacentes. Corazón de tamaño normal. Pericardio sin alteraciones. Grandes vasos hiliares y mediastínicos de trayecto y calibre conservado. Placas de ateroma calcificadas en vasos supraaórticos, arco aórtico y aorta descendente. Ateromatosis coronaria. Múltiples linfonodos mediastínicos aumentados de tamaño, el mayor de ellos para-aórtico de 27 mm. Lesiones degenerativas en cuerpos vertebrales.

Impresión:
Múltiples masas y nódulos pulmonares compatibles con diseminación secundaria de primario conocido. Adenopatías mediastínicas de aspecto metastásico. Derrame pleural bilateral moderado. Atelectasias bibasales.